TC DE TÓRAX
HALLAZGOS: Adquisiciones en espiración. Arbol tráqueo bronquial principal permeable. Se observan condensaciones bibasales, que comprometen todo el lóbulo inferior izquierdo y los segmentos basales del lóbulo inferior derecho con broncograma aéreo. Al comparar con examen previo ha aumentado la condensación a izquierda y disminuido a derecha Se observan otros pequeños focos de relleno alveolar en lóbulo superior derecho y en segmento ápico-posterior y lingular del lóbulo superior izquierdo que no estaban presentes en estudio previo No se observa derrame pleural ni neumotórax. Placas pleurales calcificadas bibasales. Corazón de tamaño levemente aumentado. Grandes vasos mediastínicos de calibre conservado, permeables. No se observan adenopatías mediastínicas. Esófago con sonda naso enteral en su interior.
IMPRESIÓN DIAGNÓSTICA: Focos de relleno alveolar múltiples bilaterales compatibles con neumonia. Enfermedad pleural relacionada al asbesto.